Hallazgos: Árbol traqueo-bronquial principal permeable. No se identifican focos de condensación. Opacidades en vidrio esmerilado en lóbulos inferiores y, en menor medida, en lóbulo medio y língula, sin bronquiectasias por tracción y panalización, con discreto respeto subpleural, que han aumentado levemente respecto a 2018 pero han permanecido estables respecto a examen de 2019. La extensión del compromiso visualmente estimada en menos de un 20%. Pequeños nódulos poligonales de hasta 4 mm, cisurales (imagen 126, 136 y 190), con aspecto de linfonodos. No se observa nódulos sospechosos. Superficies pleurales sin alteraciones. Cisura accesoria en el lóbulo superior izquierdo. Corazón de tamaño normal. Pericardio fino. Grandes vasos mediastínicos de calibre y trayecto normal. El tronco arteria pulmonar mide 25 mm. No se identifican linfonodos mediastínicos o hiliares mayores 10 mm. Linfonodo axilar izquierdo calcificado. Sin lesiones óseas de aspecto agresivo.
Impresión diagnóstica: Estabilidad de las opacidades en vidrio esmerilado bilaterales, posiblemente correspondan a enfermedad intersticial difusa tipo NSIP, en contexto de enfermedad de base (esclerodermia).